Tomografía computada de tórax

Descripción de hallazgos:
Vía aérea principal permeable con algunas secreciones en su interior. No se observa focos de condensación. Atelectasia parcial del lóbulo medio. Persiste el nódulo de 5 mm en el segmento inferior de la língula. (imagen 213), sin cambios. No han aparecido otros nódulos. Mínimo enfisema centrolobulillar. Superficies pleurales y pericardio sin alteraciones. Corazón de tamaño normal. Calcificaciones coronarias. Grandes vasos mediastínicos de calibre y trayecto normales. Placas de ateroma calcificadas en la aorta y en los vasos supraaórticos. No se observa linfonodos mediastínicos aumentados de tamaño. Esqueleto torácico sin lesiones traumáticas ni infiltrativas evidentes. Ya no se observa la lesión en la región posterior del hombro izquierdo. Leve aumento de densidad del tejido adiposo subcutáneo en relación a cambios quirúrgicos. Nódulos tiroideos hipodensos bilaterales y un nódulo calcificado en el lóbulo derecho. Vesícula biliar con un cálculo de 32 mm.

Impresión diagnóstica:
Nódulo pulmonar izquierdo de naturaleza indeterminada, sin cambios. Mínimo enfisema pulmonar. Ateromatosis aortica, coronaria y de vasos supraaórticos. Nódulos tiroideos. Colelitiasis.